Hallazgos:
Árbol tráqueo-bronquial principal permeable. Opacidades nodulares mal definidas en segmento superior del lóbulo inferior izquierdo (imágenes 54 y 49) de hasta 9 mm. No se observan imágenes de condensación. Superficies pleurales y pericardio sin alteraciones. Silueta cardíaca de tamaño normal. Grandes vasos mediastínicos de trayecto y calibre normales. Reservorio de quimioterapia en el plano subcutáneo de la región infraclavicular derecha con catéter cuyo extremo distal se encuentra en aurícula derecha. No se observan linfonodos mediastínicos aumentados de tamaño. Pequeña hernia hiatal por deslizamiento. Esqueleto torácico sin lesiones traumáticas ni destructivas.

Impresión:
Opacidades nodulares en el lóbulo inferior izquierdo que plantean diagnóstico diferencial entre lesiones inflamatorias versus implantes.